Hallazgos: Traquea y bronquios principales permeables. Opacidades reticulares periféricas bilaterales, asociado a bronquiolectasias por tracción comprometiendo tanto lóbulos superiores como inferiores.. Opacidades con patrón perilobulillar bibasal, más acentuado en pulmón derecho, No se observa condensaciones ni nódulos. Corazón de tamaño normal. Pericardio sin alteraciones. Grandes vasos mediastínicos de calibre conservado. Tronco de la arteria pulmonar mide 29 mm. No se identifican linfonodos mediastínicos aumentados de tamaño. Esqueleto óseo sin alteraciones.
Impresión: Signos de enfermedad pulmonar difusa con elementos de fibrosis y neumonia organizada, que puede ser secundaria a exposición crónica a nitrofurantoína.